Informe de TC de tórax
Antecedentes clínicos: Dorsalgia.
Hallazgos: Ascenso del hemidiafragma izquierdo. Árbol traqueobronquial principal permeable. Sin imágenes de condensación ni nódulos sospechosos. Superficies pleurales y pericardio sin alteraciones. Corazón de tamaño normal. Grandes vasos mediastínicos de trayecto y calibre normales. Calcificaciones de la pared aórtica y de ramas supraaórticas. No se observa linfonodos mediastínicos aumentados de tamaño. Esqueleto torácico sin lesiones traumáticas ni infiltrativas evidentes.
Impresión diagnóstica: Ascenso del hemidiafragma izquierdo, que pudiera estar dado por parálisis diafragmática. Ateromatosis aórtica y de troncos supraaórticos.